Tomografía computada de tórax
Hallazgos: Tráquea y bronquios principales permeables y de calibre conservado. No se observa focos de condensación ni nódulos. Opacidades lineales de aspecto residual basal derecho. Signos de leve enfermedad pulmonar intersticial basal posterior bilateral, caracterizado por opacidades lineales subpleurales. Grandes vasos de configuración normal. El tronco de la arteria pulmonar principal mide 32 mm. Corazón de tamaño normal. Linfonodos mediastínicos menores de 10 mm. En la región infraclavicular y axilar izquierda, se observan dos masas lobuladas de 10 y 11cm de diámetro. Adyacente a estas se observan otros nódulos de menor tamaño. En la región axilar izquierda no se observa masas. Adenopatías en la cadena cervical inferior izquierda y posterior de hasta 25 mm. Adenopatías en la cadena mamaria izquierda.
Impresión: Examen sin evidencias de una neoplasia intratorácica. Masas axilar e infraclavicular izquierda que pueden corresponder a conglomerado de adenopatías, asociado a adenopatías a este nivel, en la cadena cervical inferior y cadena mamaria izquierda. Se sugiere estudio histológico.